Tomografía computada de tórax

Hallazgos:
Árbol tráqueo-bronquial principal permeable. Pequeño traqueocele posterolateral derecho. Grandes vasos mediastínicos de trayecto y calibre normal. Pulmones bien insuflados, sin imágenes de condensación. Nódulos calcificados bilaterales, el mayor de 5 mm en segmento anterior del lobulo superior derecho. Nódulo sólido de 5 mm en el segmento apical del lobulo superior derecho. No se observa derrame pleural. Adenopatías axilares bilaterales. Corazón de tamaño normal. Calcificaciones parietales de aorta torácica. Linfonodos retroesofagicos inferiores, los mayores de aproximadamente 1,56 cm.

Impresión diagnóstica:
Nódulos calcificados bilaterales de aspecto benigno. Nódulo de aspecto indeterminado en el lobulo superior derecho. Adenopatías axilares y retroesofagicas.